Hallazgos:
Árbol tráqueo-bronquial principal permeable. Leve engrosamiento de paredes bronquiales sin cambios. No se observa focos de condensación. Pequeño nódulo de 3 mm en el segmento basal anteromedial del lóbulo inferior izquierdo (imagen 244), no presente en examen previo. Imágenes aisladas de enfisema centrolobulillar. Superficies pleurales sin alteraciones. Leve derrame pericárdico. Corazón de tamaño normal. Calcificaciones en arterias coronarias. No se identifica contraste en las venas yugular interna y braquiocefálica izquierdas, asociado a desarrollo de circulación colateral venosa mediastínica y de la pared torácica, compatible con trombosis crónica, sin cambios. La vena cava superior se encuentra permeable, es menor calibre en su segmento a la altura del arco aórtico. Ateromatosis cálcica aórtica y de vasos supraaórticos. No se identifica linfonodos mediastínicos aumentadas de tamaño. Esqueleto torácico sin lesiones infiltrativas.

Impresión diagnóstica:
Pequeño nódulo pulmonar del lóbulo inferior izquierdo de naturaleza indeterminada, no visible en examen previo. Leve derrame pericárdico sin cambios. Signos de trombosis crónica de las venas yugular interna y braquiocefálica izquierdas. Ateromatosis aórtica, coronaria y de vasos supraaórticos.